TC de tórax

Hallazgos:
Tráquea y bronquios principales permeables. Abundantes bandas atelectásicas en ambos campos pulmonares. Elevación del hemidiafragma derecho con atelectasia pasiva y parcial de los segmentos basales de ese lóbulo inferior. Derrame pleural laminar derecho. Corazón y vasos del mediastino de calibre y trayecto normal. La aorta ascendente mide aproximadamente 3.8 cm. Finas calcificaciones en el plano valvular aórtico.

Impresión diagnóstica:
Atelectasias bibasales. Elevación del hemidiafragma derecho. Mínimo derrame pleural a derecha. Discreta dilatación de la aorta ascendente.